Tomografía computada de tórax
Hallazgos: Vía aérea central permeable. No se observa focos de condensación. Los nódulos sólidos y subsólidos pulmonares bilaterales no presenta cambios significativos, el mayor mide 6 mm en el segmento superior del lóbulo inferior izquierdo (imagen 127). No han aparecido otros nódulos. Mínimo vidrio esmerilado subpleural bibasal, mayor a derecha, sin cambios desde 2017, inespecífico. Superficies pleurales sin alteraciones. Corazón de tamaño normal. No se observa derrame pericárdico. Calcificaciones en arterias coronarias. Grandes vasos mediastínicos de trayecto calibre normales. Pequeñas placas ateroma cálcicas en arco aórtico y aorta descendente. Pequeños linfonodos calcificados hiliares derechos. No se observan adenopatías mediastínicas ni axilares. Tiroides aumentada de tamaño. No se observa lesiones óseas infiltrativas. Acuñamiento de cuerpos vertebrales dorsales, sin cambios.
Impresión: Pequeños nódulos pulmonares bilaterales sin cambios. Ateromatosis aortocoronaria. Bocio difuso.